Tomografía computada de tórax

Antecedentes:
Cáncer de colon operado, enfermedad pulmonar intersticial. Se compara con examen de enero de 2018.

Hallazgos:
Vía aérea principal permeable. Impactaciones mucosas de la vía aérea distal y leves dilataciones bronquiolares en lóbulo medio y lóbulos inferiores. Algunas densidades mal definidas centrolobulillares en el segmento posterior del lóbulo superior derecho periféricas, sin variaciones. Opacidades reticulares y en vidrio esmerilado periféricas en los lóbulos inferiores, con escasas bronquiolectasias por tracción, que persisten en adquisición en prono y tampoco han variado significativamente. No se observa panal. No se observa nódulos pulmonares sospechosos ni derrame pleural. Grandes vasos mediastínicos permeables y de calibre normal. Corazón de tamaño normal. Reservorio de quimioterapia en región pectoral derecha, con extremo distal de catéter en vena cava superior. No se observa adenopatías. Esqueleto torácico sin lesiones de carácter infiltrativo.

Impresión:
Signos de enfermedad pulmonar intersticial leve, estable. Cambios inflamatorios de la vía aérea distal. Sin evidencias de diseminación secundaria.